TC DE TÓRAX

HALLAZGOS:
Se obtuvo adecuada opacificación del territorio arterial pulmonar, el tronco de la arteria pulmonar es de calibre normal. Las ramas principales e intrapulmonares hasta el nivel subsegmentario son permeables, sin imágenes que sugieran la presencia de trombos. En el parénquima pulmonar no se demuestra areas de condensacion , hay atelectasias subsegmentarias en ambos lobulos inferiores. No se observa derrame pleural significativo ni neumotorax. La aorta torácica es de calibre normal. Corazón de tamaño normal, en relación al ventrículo derecho - ventrículo izquierdo menor a 1, mínimo derrame pericardico. Leve enfisema y edema marcado de partes blandas de la pared torácica baja.

IMPRESIÓN DIAGNÓSTICA:
Examen sin evidencia de trombo embolismo pulmonar actual.